Tomografía computada de tórax

Hallazgos:
Vía aérea principal permeable. No se observa imágenes de condensación. Algunos nódulos pulmonares bilaterales de hasta 2 mm. No se observa derrame pleural ni neumotórax. Aorta permeable y de calibre conservado, con algunas placas parietales de ateroma, parcialmente calcificadas. Tronco de la arteria pulmonar de calibre normal. Defecto de llene endoluminales hipodensos en la vena yugular derecha y vena cava superior, compatible con trombos. Corazón de tamaño normal. Calcificaciones valvulares aórticas y en arterias coronarias. Severo engrosamiento parietal concéntrico del esófago distal y de región cardial, con estenosis severa del calibre del lumen. Linfonodos mediastínicos paratraqueales inferiores izquierdos de hasta 10 mm. Nódulo hipodenso tiroídeo derecho de 9 mm. Fractura costal de aspecto antiguo del séptimo arco costal posterior izquierdo. Incidentalmente, sólo en fase arterial, se identifica lesión focal hepática hipervascular de 10 mm de diámetro en la periferia del lóbulo hepático derecho

Impresión diagnóstica:
Engrosamiento parietal de esófago distal y región cardial de aspecto neoplásico asociado a adenopatías regionales y mediastínicas. Pequeños nódulos pulmonares bilaterales de naturaleza indeterminada. Ateromatosis cálcica aórtica y de arterias coronarias. Nódulo tiroídeo derecho. Trombosis parcial de vena yugular interna derecha y vena cava superior. Lesión focal hepática hipervascular que se sugiere caracterizar con RM.